Tomografía computada de tórax
Descripción de hallazgos: Vía aérea principal permeable. No se observa focos de condensación ni nódulos sospechosos. Finas bandas atelectásicas bibasales. Nódulo en vidrio esmerilado de 4 mm lingular inferior (imagen 222) aislado, sin indicación de seguimiento. Superficies pleurales sin alteraciones. Corazón de tamaño normal. Grandes vasos mediastínicos de trayecto y calibre normal. No se observa adenopatías mediastínicas. Tampoco lesiones óseas de aspecto agresivo. Tiroides de tamaño normal con pequeño nódulo hipodenso derecho de 5 mm.
Impresión: Sin evidencia de injuria pulmonar por tóxicos. Pequeño nódulo tiroideo derecho.